Hallazgos:
Artefacto de movimiento. Tráquea y bronquios principales permeables. Traqueostomía bien situada. Respecto de examen previo del 12 de Junio de 2013, ha disminuido significativamente de tamaño la colección pleura pulmonar líquida - aérea izquierda, persistiendo moderado neumotórax. La colección pleural derecha ha disminuido levemente de tamaño. Tubos pleurales a izquierda con extremos hacia los segmentos superiores del espacio pleural. Focos de relleno alveolar en el segmento apical del lóbulo superior derecho y apicoposterior del lóbulo superior izquierdo. Atelectasia subsegmentarias de los lóbulos inferiores. Aorta permeable, con leve dilatación de la región sinusal. Tronco de la arteria pulmonar de calibre normal. Corazón de tamaño normal. Moderado derrame pericárdico. Linfonodos mediastínicos de tamaño normal. Catéter venoso izquierdo con extremo en vena cava superior. Sonda enteral con extremo en esófago distal. Moderado enfisema de las partes blandas cervical y de la pared toracoabdominal mayor a izquierda. Leve neumomediastino.

Impresión:
Colecciones líquido-aéreas pleura pulmonares bilaterales, mayor a izquierda, de menor tamaño que en examen previo. Moderado neumotórax izquierdo. Focos de relleno alveolar de lóbulos superiores. Moderado derrame pericárdico. Moderado enfisema de las partes blandas cervicales y toracoabdominal mayor a izquierda y leve neumomediastino.